Descripción de hallazgos:
Lobectomía superior izquierda Árbol tráqueo-bronquial principal remanente permeable. Grandes vasos mediastínicos de trayecto y calibre normal. Pulmones bien insuflados, sin sombras de condensación. Nódulo con atenuación en vidrio esmerilado de 12 mm de diámetro en el segmento posterior del lóbulo superior derecho. Nódulo con atenuación en vidrio esmerilado de 10 mm en el segmento superior del lóbulo inferior izquierdo. Imagen cistoídea subpleural apical derecha de 15 mm de diámetro mayor. No se observa derrame pleural. No se observa linfonodos mediastínicos aumentados de tamaño. Corazón de tamaño normal.

Impresión:
Nódulos pulmonares con atenuación en vidrio esmerilado, sin variaciones respecto a Tomografía de Julio 2011.